Informe de TC de tórax

Hallazgos:
Árbol traqueo-bronquial principal permeable. Tenue engrosamiento de la pared bronquial de predominio bibasal. Pequeños focos de condensación en los segmentos superiores en ambos lóbulos inferiores. No se identifican nódulos mayores de 5 mm. Atelectasias sub segmentarias bibasales. Superficies pleurales y pericardio sin alteraciones. Corazón de tamaño normal. Grandes vasos mediastínicos de trayecto y calibre normales. Ateromatosis del arco aórtico. No se observan linfonodos mediastínicos aumentados de tamaño. Algunas adenopatías retropectorales bilaterales de hasta 11 mm. Esqueleto torácico sin lesiones.

Impresión:
Focos de condensación en los segmentos superiores de ambos lóbulos inferiores. Atelectasias subsegmentarias bibasales. Algunas adenopatías retropectorales bilaterales.